Descripción de hallazgos:
Artefacto de movimiento que degrada la calidad de la imagen. Árbol tráqueo bronquial principal permeable. Atelectasias pasivas bi basales y banda atelectásica língula inferior. No se identifican focos de condensación. No se demuestra nódulos mayores de 4 mm. Derrame pleural leve - moderado bilateral, de predominio izquierdo, sin realce de la hojas pleurales. Pericardio sin alteraciones. Corazón de tamaño normal. Grandes vasos mediastínicos de trayecto y calibre normales. Catéter venoso yugular izquierdo con su extremo distal insinuado en aurícula derecha. Algunas burbujas de enfisema de partes blandas en la región supraclavicular derecha, y pared torácica inferior izquierda.. No se observan adenopatías mediastínicas ni hiliares. Sonda enteral avanzada hacia abdomen. Esqueleto torácico sin lesiones traumáticas ni infiltrativas evidentes.

Impresión:
Derrame pleural bilateral, de mayor cuantía a izquierda. Atelectasias pasivas bi basales.